TC de tórax
Hallazgos: Aorta torácica de trayecto y calibre normal. Las dimensiones de la raíz aortica son : - Anillo valvular: 23 mm - Región sinusal: 32 mm - Unión sinotubular: 24 mm - Aorta ascendente: 30 mm La aorta descendente mide 26 mm. Arteria pulmonar a nivel de la bifurcación de calibre normal. El tronco de la arteria pulmonar mide 27 mm. Cámaras cardiacas de tamaño normal. Árbol tráqueo-bronquial principal permeable. Grandes vasos mediastínicos de trayecto y calibre normal. Pulmones bien insuflados, sin imágenes de condensación ni nódulos. No se observa derrame pleural. No se observa linfonodos mediastínicos aumentados de tamaño.
Impresión: Examen sin evidencia de dilatación aneurismática de aorta torácica.